DESCRIPCIÓN DE HALLAZGOS: Examen técnicamente adecuado, con buena opacificación de la arteria pulmonar y sus ramas. Defecto de llene central para ramas arteriales subsegmentarias del segmento basal posterior del LII. Tronco de la arteria pulmonar de 25 mm de diámetro. Cámaras cardiacas de tamaño conservado, con relación VD/VI < 1. Grandes vasos mediastínicos sin alteraciones. Ateromatosis mixta aórtica y de vasos supraaórticos y coronarios. No se observan adenopatías mediastínicas. Superficies pleurales y pericardio sin alteraciones. Árbol traqueo-bronquial principal permeable. Enfisema centroacinar confluente y paraseptal sustancial. Nódulo sólido con gruesa calcificación de tipo pop corn, con pedículo subpleural de 15 mm, en el segmento anterior del LSI. No se observa otros nódulos mayores de 6 mm ni imágenes de condensación. Esqueleto torácico sin lesiones.
IMPRESIÓN: Tromboembolismo pulmonar subsegmentario basal posterior izquierdo, de aspecto agudo y sin signos de sobrecarga derecha. Enfisema pulmonar severo. Nódulo parcialmente calcificado en LSI, de aspecto benigno. Ateromatosis aortocoronaria y de vasos supraaórticos.